Tomografía computada de tórax

Descripción de hallazgos:
Examen con artefacto de movimiento y escasa insuflación pulmonar. Vía aérea principal permeable. No se identifican imágenes de condensación ni nódulos sospechosos. Superficies pleurales lisas. No se observa derrame pleural. Corazón de tamaño normal, sin derrame pericárdico. Grandes vasos mediastínicos de trayecto y calibre normales. Ateromatosis parcialmente calcificada de la aorta, vasos supraaórticos y arterias coronarias. No se observan adenopatías mediastínicas. Esqueleto torácico sin lesiones óseas de aspecto agresivo. Nódulo tiroideo calcificado izquierdo.

Impresión:
Ateromatosis aórtica. Nódulo tiroideo izquierdo.